INFORME DE TC DE TÓRAX

HALLAZGOS:
Árbol traqueo-bronquial principal permeable. Persiste, sin variación significativa la condensación parcial de ambos lóbulos superiores, mayor la derecha. No ha variado un nódulo pulmonar de 5 mm en LSI (imagen 58). El LID y LM se encuentran mejor ventilados, con un menor grado de atelectasia, al igual que el LII. Enfisema pulmonar leve, de predominio en los lóbulos superiores. Mínimo neumotórax izquierdo, que ha disminuido respecto a estudio previo. Tubo pleural con extremo distal en el ápice pulmonar ipsilateral. Moderado derrame pleural bilateral con componente cisural, no se observa realce de las hojas pleurales. Imagen densa de 20 mm de espesor que

IMPRESIÓN:
Corazón de tamaño normal. No se observa derrame pericárdico. Dilatación del tronco del tronco de la arteria pulmonar mide 34 mm . Resto de grandes vasos mediastínicos de calibre y trayecto conservado. Ateromatosis aórtica y troncos supraaórticos. Estenosis crítica del origen de la arteria vertebral izquierda, que como variante corresponde a una rama independiente directamente del arco aórtico. Adenopatías mediastínicas de hasta 13 mm de diámetro menor de ubicaciones subaórtica, paratraqueales derecha e hiliares bilaterales. Enfisema de partes blandas en hemitórax izquierdo, de menor cuantía. Vía venosa central yugular izquierda con extremo en vena cava superior. Vía venosa supraclavia derecha con extremo distal insinuado en aurícula derecha.